Tomografía computada de tórax
Hallazgos: Árbol traqueo-bronquial principal permeable. Pequeño divertículo traqueal de 3 mm. No se observan focos de relleno alveolar. Algunas tenues opacidades basales derechas, en un área previamente comprometida por relleno alveolar, probablemente de naturaleza residual. No se observan nódulos pulmonares. No se observa derrame pleural ni pericárdico. Corazón de tamaño normal. Grandes vasos mediastínicos de calibre y trayecto normales. Ateromatosis cálcica aórtica y de vasos supraaórticos. Se observa linfonodos mediastínicos aumentado de tamaño. Esqueleto torácico sin lesiones traumáticas ni destructivas.
Impresión: Ateromatosis aórtica y de vasos supraaórticos.